Tomografía computada de tórax

Hallazgos:
Vía aérea principal permeable. Pulmones disminuidos de volumen. Ascenso del hemidiafragma derecho. Persiste compromiso fibrosante pulmonar bilateral de predominio peribroncovascular, caracterizado por bronquiectasias por tracción y vidrio esmerilado parcheado, sin gradiente craneocaudal, de similar extensión. El vidrio esmerilado parcheado ha aumentado en el lóbulo medio y la língula. Algunos quistes pulmonares bilaterales, sin cambios. No se observa condensaciones ni nódulos sospechosos. Leve enfisema pulmonar paraseptal. No se identifica derrame pleural. Grandes vasos mediastínicos de calibre conservado, el tronco de la arteria pulmonar mide 25 mm. Corazón de tamaño normal, no se observa derrame pericárdico. No se identifica adenopatías mediastínicas. Esqueleto torácico sin lesiones traumáticas o destructivas. Disminución difusa de la densidad hepática.

Impresión:
Enfermedad pulmonar difusa fibrosante con patrón inconsistente con UIP, posiblemente en contexto de enfermedad de base, con aumento del vidrio esmerilado en lóbulo medio y língula, lo que puede traducir progresión de la enfermedad. Esteatosis hepática difusa.